TC DE TÓRAX

DESCRIPCIÓN DE HALLAZGOS:
Vía aérea central permeable. Divertículo traqueal de 28 mm en su aspecto posterolateral derecho. Escasas secreciones mucosas en tráquea. Leve dilatación bronquiolar bibasal. Nódulos pulmonares calcificados derechos de hasta 7 mm, benignos. No se observa nódulos sospechosos. Trazas de enfisema centrolobulillar en el lóbulo medio. No se identifica focos de condensación. No se reconoce derrame pleural. Grandes vasos mediastínicos de calibre y trayecto conservados. Ateromatosis calcificada aórtica y de vasos supraaórticos. No se identifica adenopatías mediastínicas. Linfonodos mediastínicos e hiliares derechos calcificados. Esqueleto sin lesiones traumáticas ni infiltrativas. Glándula tiroidea aumentada de tamaño, predominantemente en el lóbulo tiroideo derecho, el cual se extiende hacia mediastino superior. Presenta múltiples nódulos de hasta 20 mm, alguno de ellos parcialmente calcificados. Dilatación de vía biliar intra y extrahepática, de hasta 13 mm en el colédoco intrapancreático.

IMPRESIÓN DIAGNÓSTICA:
Bocio multinodular con extensión intratorácica. Ateromatosis calcificada aórtica. Dilatación de vía biliar intra y extrahepática.